TC de tórax

Descripción de hallazgos:
Tráquea y bronquios permeables. No se observan nódulos pulmonares sospechosos. Quiste enfisematoso en el lóbulo superior izquierdo. Banda atelectásica basal izquierda. Grandes vasos mediastínicos y corazón sin cambios. Han disminuido de tamaño las adenopatías mediastínicas que se observan en estudio previo. Actualmente no se observan ganglios mayores de 10 mm. También han disminuido de tamaño las adenopatías supraclaviculares. Vía venosa con extremo en vena cava superior. No se observan lesiones óseas destructivas.

Impresión:
Disminución de tamaño de las adenopatías mediastínicas y supraclaviculares al comparar con estudio anterior.